Tomografía computada de tórax

Hallazgos:
Tubo endotraqueal con extreme distal a 4.5 cms de la carina. Sonda enteral con extremo distal en fondo gástrico. Catéter venoso central con extremo distal en tronco braquiocefálico derecho, insinuándose a VCS. . Árbol tráqueo-bronquial principal permeable. Grandes vasos mediastínicos de trayecto y calibre normal. Acentuado neumomediastino, enfisema de las partes blandas con extensión a cuello y axila, y enfisema del intersticio pulmonar a izquierda. Además se observa un leve neumotórax izquierdo. Foco de condensación del lóbulo inferior izquierdo, asociado a desplazamiento de la cisura, de aspecto atelectásico. Además se observan algunos focos de condensación en el lóbulo superior, medio e inferior derechos. No se observa derrame pleural. No se observa linfonodos mediastínicos aumentados de tamaño. Corazón de tamaño normal.

Impresión:
Neumomediastino, enfisema del intersticio pulmonar y subcutáneo, y leve neumotórax izquierdo. Hallazgos que pueden ser secundarios a barotrauma. Múltiples focos de condensación según lo descrito. Pueden estar en el contexto de focos de atelectasia sin poder descartar aspiración. Se sugiere controlar